Tomografía computada de tórax

Hallazgos:
Nódulo de 1,6 mm de diámetro en el segmento posterior del lóbulo superior derecho. Nódulo de 4 mm en el segmento anterior del lóbulo superior derecho. Nódulo de 5 mm de diámetro en el segmento medial del lóbulo medio. Nódulo de 4,6 mm de diámetro en el segmento superior del lóbulo inferior derecho. Nódulo de 6,4 mm de diámetro en el segmento superior del lobulo inferior derecho, en el plano de la cisura mayor . Nódulo de 2,5 mm de diámetro en el segmento lateral del lóbulo medio. Nódulo de 2,9 mm de diámetro en el segmento lateral del lóbulo medio. Nódulo con atenuación en vidrio esmerilado de 7,5 mm de diámetro en el segmento basal lateral del lóbulo inferior izquierdo. Nódulo de 4,8 mm de diámetro subpleural en el segmento basal posterior del lóbulo inferior izquierdo. Opacidad nodular aplanada en el plano de la cisura menor a derecha de aproximadamente 4,6 mm de diámetro en el eje menor. El árbol traqueobronquial principal se observa permeable. Se observa una atelectasia subsegmentaria en el lóbulo superior izquierdo, con oclusión de un pequeño bronquio subsegmentario del segmento ápico-posterior. No se observa lesión ósea. Cámaras cardiacas de tamaño normal. No se observa linfonodos mediastínicos aumentados de tamaño.

Impresión diagnóstica:
Nódulos pulmonares en los segmentos descritos. Atelectasia subsegmentaria en el lóbulo superior izquierdo.